Hallazgos:
Se logra adecuada concentración del medio de contraste a nivel del tronco de la arteria pulmonar. No se identifican defectos de llenado sugerentes de trombos. La relación ventrículo derecho/ventrículo izquierdo es menor a 1. Grandes vasos mediastínicos de trayecto y calibre normal. El tronco de la arteria pulmonar mide 29 mm, la aorta ascendente mide 33 mm y la descendente 26 mm, con placas ateromatosas cálcicas en arco aórtico, origen del tronco celíaco y de ambas arterias renales, las que se encuentran permeables. Arteria mesentérica superior permeable y de calibre conservado. Árbol tráqueo-bronquial principal permeable. Pulmones regularmente insuflados, sin imágenes de condensación ni nódulos. En relación a ambos lóbulos inferiores, de predominio en segmentos basales, se identifican líneas reticulares asociadas a la presencia de bronquiectasias cilíndricas. No se observa derrame pleural. No se observa linfonodos mediastínicos aumentados de tamaño. Corazón de tamaño normal. Hígado de contornos nodulares, prominencia del lóbulo caudado y cisuras.

Impresión:
Examen negativo para tromboembolismo pulmonar. Leve dilatación bronquial cilíndrica en los lóbulos inferiores. Ateromatosis aórtica. Signos de daño hepático crónico.